Descripción de hallazgos:
Raíz aórtica: Válvula aórtica bicúspide bicomisural con rafe calcificado entre los senos coronarios. Score de Calcio de 744 UA. Las medidas del anillo valvular aórtico son aproximadamente: - Diámetro mínimo 1,82 cm. - Diámetro máximo 2,3 cm. - Diámetro medio 2,06 cm - Perímetro 6,60 cm - Área del anillo 3,24cm2 No se observan calcificaciones en anillo ni en tracto de salida VI Senos de Valsalva; 3,0 x 2,7 cm Unión sino tubular: 2,4 cm Diámetro de la aorta ascendente máximo: 3,7 cm. Distancia del anillo a tronco coronario izquierdo: 1,52 cm Distancia del anillo a la arteria CD: 1,36 cm. Ángulo de mejor proyección de trabajo: RAO 7 CAUD 41 Aorta torácica Segmento torácico de calibre normal, con placas ateromatosas hipodensas, parcialmente calcificadas. Presentada mínima ateromatosis en aorta ascendente y moderada en el cayado y aorta torácica descendente. Arco aórtico y aorta torácica descendente con calcificación grado 1. Las medidas de la aorta torácica son las siguientes: -Cayado aórtico proximal: 2,8 cm. -Cayado aórtico media 2,2 cm. -Cayado aórtico distal 2,1 cm. -Aorta torácica descendente proximal 2,7 cm. -Aorta descendente supradiafragmática 1,9 cm. Aorta abdominal. Aorta abdominal permeable, con leve a moderada ateromatosis mixta. No se identifican flap de disección, pseudo aneurismas ni hematomas intramurales. Medidas aproximadas: A nivel de la arteria mesentérica superior: 1,4 cm. A nivel de las arteria renales: 1,2 cm. Diámetro mínimo en la aorta abdominal infrarrenal 0,7 cm. Grado de calcificación 2. Arterias renales permeables, sin estenosis significativas. Arterias polares renales bilaterales. Eje ilio-femoral derecho Arteria ilíaca común derecha con calcificación grado 1, no elongada y diámetro mínimo de 4,2 mm. Arteria ilíaca externa derecha con grado de calcificación 1, no elongada y diámetro mínimo de 5, 8 mm. Arteria femoral común derecha sin calcificaciones, no elongada, diámetro mínimo de 4 mm. Eje ilio-femoral izquierdo: Arteria ilíaca común izquierda con calcificación grado 1, no elongada y diámetro mínimo de 5,2 mm. Arteria ilíaca externa izquierda con calcificación grado 1, no elongada y diámetro mínimo de 3 mm. Arteria femoral común izquierda sin calcificaciones, no elongada y diámetro mínimo de 4,4 mm. Accesos vasculares supraaórticos: Arteria subclavia derecha con diámetro de 5,4 mm, grado calcificación 0, no elongada. Arteria subclavia izquierda con diámetro mínimo de 4,2 mm, grado calcificación 0 no elongada Arteria carótida común derecha con diámetro mínimo de 6,8 mm, con calcificación grado 0, no elongada. Arteria carótida común izquierda con diámetro mínimo de 6,2 mm, calcificación grado 0, no elongada. Otros Moderado enfisema pulmonar bilateral. Nódulos centrolobulillares en ambos lóbulos superiores, como signos de enfermedad de vía aérea pequeña. Imagen pseudonodular en lóbulo superior izquierdo asociado a bronquiectasias de hasta 15 mm en su eje axial mayor (imagen 116), ya descrito en tomografías previas.

Impresión:
Válvula aórtica bicúspide. Sievers 1. Moderada ateromatosis mixta aortoilíaca, con mínimas calcificaciones en aorta ascendente. Accesos vasculares periféricos de ambas extremidades inferiores y subclavio izquierdo de amplitud insuficiente (calibre menor a 5,5 mm). Accesos vasculares subclavio derecho en diámetro límite y ambos carotídeos de amplitud suficiente. Imagen seudonodular izquierda de naturaleza indeterminada. Enfisema pulmonar.